HALLAZGOS: Adecuado contraste de la arteria pulmonar y sus ramas principales. No se observa defectos de llene sugerentes de trombos. Tronco arterial pulmonar de calibre normal. Cámaras cardíacas de tamaño. No se observa derrame pericárdico. Aorta torácica de calibre normal. No se identifica adenopatías mediastínicas. No se observa derrame pleural. Vía aérea principal permeable. No se observa nódulos pulmonares sospechosos ni focos de condensación. Esqueleto torácico sin lesiones destructivas.
IMPRESIÓN DIAGNÓSTICA: Sin evidencias de tromboembolismo pulmonar.